Hallazgos:
Examen limitado por artefacto de movimiento respiratorio. Árbol traqueo-bronquial principal permeable. Opacidades en vidrio esmerilado peribroncovasculares bilaterales asociado a leve engrosamiento septal liso. No se identifica foco de condensación ni nódulos pulmonares mayores de 6 mm. Derrame pleural bilateral moderado a derecha y laminar a izquierda. Asociado a atelectasias pasivas. Corazón severamente aumentado de tamaño en forma global. Leve cantidad de derrame pericárdico. Grandes vasos mediastínicos de trayecto y calibre normales. Ateromatosis aórtica. No se observan linfonodos mediastínicos aumentados de tamaño. Esqueleto torácico sin lesiones infiltrativas evidentes.

Impresión:
Signos de edema pulmonar intersticial. Severa cardiomegalia y leve cantidad de derrame pericárdico. Derrame pleural bilateral moderado a derecha y laminar a izquierda. Ateromatosis aórtica